Informe de TC de tórax

Hallazgos:
Árbol tráqueo-bronquial principal permeable. Grandes vasos mediastínicos de trayecto y calibre normal. Arteria Pulmonar mide 28 mm, Aorta ascendente 33mm y descendente 28mm. Pulmones bien insuflados, sin imágenes de condensación Nódulos pulmonares de 4 y 5 mm en el lóbulo inferior derecho. Hay otros pequeños nódulos menores de 3 mm. No se observa derrame pleural. No se observa linfonodos mediastínicos aumentados de tamaño. Corazón de tamaño normal. Estructuras óseas torácicas sin alteraciones. Tiroides aumentada de tamaño, con nódulos en istmo y ambos lóbulos.

Impresión:
Nódulos pulmonares de naturaleza indeterminada. Bocio multinodular.